Tomografía computada de tórax
Hallazgos: Árbol tráqueo-bronquial principal permeable. Grandes vasos mediastínicos de trayecto normal. Calcificaciones parietales de la aorta, troncos supraaórticos y arterias coronarias. La arteria pulmonar principal mide 31 mm Nódulo de 13 mm de contorno lobulado en el segmento apicoposterior del lobulo superior izquierdo, adyacente a los ejes broncovasculares. Adenopatías intrapulmonares en el LSI que disminuyen el calibre de la arteria para el segmento apicoposterior. Adenopatías hiliares izquierdas de hasta 11 mm en el eje menor. Adenopatías mediastínicas aortopulmonares, precarinales y paratraqueales derechas de 16 mm, 22 mm y 29 mm, respectivamente. Leve derrame pleural izquierdo, de menor cuantía que examen previo. Corazón de tamaño normal, leve derrame pericárdico. Linfonodos axilares derechos que ha aumentado de tamaño al comparar con examen anterior.
Impresión: Nódulo pulmonar izquierdo y adenopatías hiliares, mediastínicas e intrapulmonares compatibles con enfermedad metastásica. Leve derrame pleural izquierdo. Leve derrame pericárdico. Ateromatosis aórtica, de troncos supraaorticos y arterias coronarias. Aumento de calibre de la arteria pulmonar Adenopatías axilares derechas